Tomografía computada de tórax

Antecedentes clínicos:
Control cáncer de colon etapa III, adyuvancia.

Descripción de hallazgos:
Vía aérea principal permeable. Leve enfisema pulmonar paraseptal. No se observa focos de condensación. Opacidad nodular peribroncovascular de 7 mm en el segmento medial del lóbulo medio (imagen 171). Otro nódulo sólido de 3 mm subpleural en el segmento basal lateral del lóbulo inferior derecho (261). Bandas atelectásicas bibasales. No se observa derrame pleural ni nódulos en la superficie pleural. Grandes vasos mediastínicos permeables y calibre normal, con algunas placas de ateroma de predominio hipodenso en la aorta. Corazón de tamaño normal. Aneurisma del septo interventricular, de aproximadamente 15 mm de profundidad. No se observa derrame pericárdico. Reservorio de quimioterapia pectoral derecho, con extremo de catéter en vena cava superior. Pequeña hernia hiatal por deslizamiento. Esqueleto torácico sin lesiones destructivas.

Impresión diagnóstica:
Nódulos pulmonares derechos, de naturaleza indeterminada. Enfisema pulmonar. Ateromatosis aórtica. Hernia hiatal.